Tomografía computada de tórax

Hallazgos:
Examen técnicamente adecuado, con buena opacificación de la arteria pulmonar y sus ramas. No se observa defectos de llene en el árbol arterial pulmonar compatibles con trombos. Tronco de la arteria pulmonar de 35 mm de diámetro. Cámaras cardiacas de tamaño conservado, con relación VD/VI < 1. Restantes vasos mediastínicos de calibre y trayecto normales, con placas de ateroma calcificadas en el arco aórtico y aorta descendente. No se observa linfonodos mediastínicos aumentados de tamaño. Leve derrame pleural bilateral, mayor a derecha. Superficie pericárdica sin alteraciones. Árbol traqueo-bronquial principal permeable. No se observa imágenes de condensación ni nódulos pulmonares de carácter sospechoso. Pequeña opacidad pulmonar perilobulillar en el segmento apical del lóbulo superior derecho, inespecífica. Atelectasias subsegmentarias en ambas bases. Esqueleto torácico sin lesiones traumáticas ni infiltrativas evidentes. Nódulo hipodenso en el lóbulo tiroideo izquierdo de 9 mm. Sonda enteral con extremo distal bajo diafragma.

Impresión:
Examen sin evidencias de tromboembolismo pulmonar. Dilatación de la arteria pulmonar, sugerente de hipertensión pulmonar. Leve derrame pleural bilateral. Ateromatosis aórtica. Nódulo tiroideo izquierdo.